TC de tórax
Descripción de hallazgos: Tráquea y bronquios principales permeables. En el lóbulo superior derecho, adyacente a la cisura menor se visualiza un nódulo de 4,5 mm. En el segmento posterior del lóbulo inferior izquierdo se observa un nódulo de 4 mm y en el segmento ántero-medial del lóbulo inferior izquierdo se visualiza una opacidad nodular periférica de 5 mm. Bandas lineales atelectásicas basales bilaterales. No se observa derrame pleural. Grandes vasos de configuración y calibre conservado. Corazón de tamaño normal. No se observan linfonodos hiliares o mediastínicos aumentados de tamaño.
Impresión diagnóstica: Pequeños nódulos pulmonares de aspecto tomográfico indeterminado. Se sugiere controlar.